TC de tórax
Descripción de hallazgos: Examen técnicamente adecuado, con buena opacificación de la arteria pulmonar y sus ramas. No se observan defectos de llene en el árbol arterial pulmonar compatibles con trombos. Tronco de arteria pulmonar de 25 mm de diámetro. Corazón de tamaño conservado, con relación VD/VI menor a 1. Grandes vasos mediastínicos sin alteraciones. Adenopatías subcarinales e hiliar derecha de hasta 12 mm en el eje menor. Árbol traqueo-bronquial principal permeable. Opacidades en vidrio esmerilado mal definidas, de predominio periférico. Superficies pleurales y pericardio sin alteraciones. Esqueleto torácico sin lesiones traumáticas ni destructivas.
Impresión diagnóstica: Examen negativo para tromboembolismo pulmonar. Opacidades en vidrio esmerilado bilaterales, altamente sugerentes de neumonía COVID 19. Adenopatías mediastínicas.